Hallazgos:
Árbol traqueo-bronquial principal permeable. No se observa focos de condensación. Persiste el nódulo en vidrio esmerilado del segmento apical del lóbulo superior derecho, sin cambios significativos (imagen 67). Nódulo calcificado parcialmente del segmento apical del lóbulo superior derecho mide 4 mm, sin cambios (imagen 62). No han aparecido nuevos nódulos. No se identifica engrosamiento ni derrame pleural. Tampoco hay neumotórax. Corazón de tamaño normal. No se visualiza engrosamiento ni derrame pericárdico. Grandes vasos mediastínicos de trayecto y calibre conservados. No se observa adenopatías hiliares ni mediastínicas. Esqueleto torácico sin evidencia lesión ósea traumática ni destructiva.

Impresión diagnóstica:
Nódulo apical derecho, sin cambios. Resto del estudio sin hallazgos relevantes.